Informe de TC de tórax
Hallazgos: Árbol tráqueo-bronquial principal permeable. Tubo endotraqueal bien situado. Grandes vasos mediastínicos de trayecto y calibre normales. Ascenso del hemidiafragma derecho sin evidentes defectos o herniación. Derrame pleural bilateral leve a moderado, de menor cuatía respecto a examen previo No se observa linfonodos mediastínicos aumentados de tamaño. Corazón de tamaño normal. Fractura por estallido de T2, asociada a espondilolisis y a anterolistesis grado IV de T2 sobre T3, con fragmentos óseos en canal medular. Pigtail situado en cavidad pleural a nivel de seno costofrenico izquierdo. Via venosa deracha con extremo distal en vena cava superior. Via venosa izquierda con extremo en el tronco de la arteria pulmonar. Sonda enteral avanzada hasta abdomen.
Impresión: Fractura por estallido de T2. Derrame pleural bilateral menor cuatía respecto a examen previo.